Informe de TC de tórax
Hallazgos: Artefactos por movimiento respiratorio que limitan parcialmente la evaluación. Árbol traqueobronquial principal permeable. Engrosamiento difuso de las paredes bronquiales. Enfisema moderado a severo centrolobulillar, panlobulillar y paraseptal de predominio apical. Algunas bulas en lóbulos superiores. Parénquima pulmonar sin imágenes de condensación. Algunos nódulos sólidos pequeños menores a 4 mm, de aspecto inespecífico (Imágenes 90, 93, 99, 113, 132, 144, 148 y 172) Superficies pleurales y pericardio sin alteraciones. Corazón de tamaño normal. Gruesas calcificaciones valvulares aórticas. Grandes vasos mediastínicos de trayecto y calibre normales. Ateromatosis cálcica del arco aórtico, aorta descendente y arteria coronarias. No se observa linfonodos mediastínicos aumentados de tamaño. Sin lesiones óseas traumáticas ni destructivas. Nódulo tiroideo izquierdo, de 15 mm, hipodenso con calcificaciones periféricas.
Impresión: Enfisema.pulmonar moderado a severo. Valvulopatía aórtica. Ateromatosis aortocoronaria. Nódulo tiroideo izquierdo.